HALLAZGOS:
Aorta de trayecto y calibre conservado. Presenta algunas placas calcificadas en el arco aórtico distal al origen de los vasos supraaórticos y otra pequeña placa calcificada en la porción sinusal. Placas ateromatosas calcificadas en origen de vasos supraaórticos. Tronco de la arteria pulmonar mide 24 mm. Corazón de tamaño normal. Extensas calcificaciones en vasos coronarios. Árbol traqueobronquial principal permeable. Parénquima pulmonar sin imágenes de condensación ni nódulos sospechosos. Bandas atelectásicas bibasales. Superficies pleurales y pericardio sin alteraciones. No se observa linfonodos mediastínicos aumentados de tamaño. No se aprecia lesiones óseas traumáticas ni destructivas evidentes.

IMPRESIÓN:
Ateromatosis aortocoronaria y de vasos supraaórticos.